Descripción de hallazgos: Árbol traqueo-bronquial principal permeable. Broncocele con impactación mucosa parcial en el segmento apical del lóbulo superior derecho , pequeñas bronquiectasias cilíndricas de segmento medial del lóbulo medio, asociada a algunas bandas fibrosas. Pulmones adecuadamente insuflados, sin imágenes de condensación ni nódulos. Superficies pleurales y pericardio sin alteraciones. Corazón de tamaño normal. Grandes vasos mediastínicos de trayecto y calibre normales. Ateromatosis aórtica. No se observan linfonodos mediastínicos aumentados de tamaño. Linfonodos hiliares levemente aumentados de tamaño, bilateral. Esqueleto torácico sin lesiones.
Impresión diagnóstica: Ateromatosis aórtica. Bronquiectasias leves aisladas, y un broncocele en el lóbulo superior derecho.